Tomografía computada de tórax

Antecedentes:
Disnea en estudio.

Descripción de hallazgos:
Tráquea y bronquios permeables. Leve engrosamiento de paredes bronquiales y secreciones endobronquiales. Disminución de volumen de aspecto cicatricial y dilatación bronquial en la región medial del lóbulo inferior derecho. No se observan focos de condensación o nódulos mayores de 3 mm. Engrosamiento y calcificaciones pleurales izquierdas de aspecto secuelar. Aorta torácica y arteria pulmonar de calibre conservado. Placas de calcio en la pared aórtica. Corazón de tamaño normal. Linfonodos hiliares y mediastínicos tamaño normal. Tiroides aumentada de volumen con quiste con calcificación de sus paredes. Estructura ósea sin lesiones destructivas o infiltrativas.

Impresión:
Signos inflamatorios de la vía aérea. Disminución de volumen cicatricial en la región medial del lóbulo inferior derecho. Engrosamiento pleural con calcificaciones en el hemitórax izquierdo, secuelar.